TOMOGRAFÍA COMPUTADA DE TÓRAX

HALLAZGOS:
Examen técnicamente adecuado, con adecuada opacificación de la arteria pulmonar y sus ramas. No se observan defectos de llene en las ramas de la arteria pulmonar compatibles con trombos. Tronco de la arteria pulmonar de calibre normal, mide 27 mm de diámetro. Cámaras cardíacas de tamaño conservado con relación VD/VI menor a uno. Calcificaciones coronarias. Restantes vasos mediastínicos de trayecto y calibre normales. Ateromatosis calcificada de aorta torácica. Superficies pleurales y pericárdicas sin alteraciones. Pulmones sin imágenes de condensación ni nódulos sospechosos. Densidades lineales subpleurales bibasales posiblemente por hipoinsuflación. Nódulo calcificado en el lóbulo inferior derecho, benigno. Linfonodos paracardiacos y paraesofágicos derechos de hasta 15 mm de diámetro menor. Algunos linfonodos mediastínicos parcialmente calcificados. Lesión osteolítica de aspecto agresivo en el cuerpo vertebral de T10.

IMPRESIÓN:
Examen sin evidencias de tromboembolismo pulmonar. Adenopatías paraesofágicas y paracardíacas derechas. Lesión osteolítica en cuerpo vertebral de T10, sugerente de implante secundario. Ateromatosis aortocoronaria y de troncos supraaórticos. /addendum 5-Nov-14 Addendum creado por [NOMBRE] Addendum: Áreas hipodensas mal delimitadas hepáticas en el lóbulo derecho y adenopatías retroperitoneales de hasta 12 mm.